INFORME DE TC DE TÓRAX

HALLAZGOS:
El examen logra buena opacificación de la arteria pulmonar y sus ramas principales, derecha e izquierda, lobares y segmentarias, se observa artefacto de movimiento en algunos segmentos evaluados. No se observan defectos de llene en el árbol arterial pulmonar compatibles con trombos. Tronco de la arteria pulmonar de 32 mm de diámetro. Cámaras cardiacas de tamaño conservado, con relación VD/VI < 1. Grandes vasos mediastínicos de trayeto y calibre conservados. Leve ateromatosis aórtica. No se observan linfonodos mediastínicos aumentados de tamaño. Superficies pleurales y pericardio sin alteraciones. Árbol traqueo-bronquial principal permeable. Pulmones adecuadamente insuflados, sin imágenes de condensación ni nódulos mayores de 3 mm. Bandas atelectásicas bibasales y en segmento lingular inferior.

IMPRESIÓN:
Examen sin evidencias de tromboembolismo pulmonar. Leve dilatación del tronco de arteria pulmonar, lo que puede traducir hipertensión pulmonar. Bandas atelectásicas bibasales y en segmento lingular inferior. Leve ateromatosis aortocoronaria.